Tomografía computada de tórax

Descripción de hallazgos:
Árbol traqueo - bronquial principal permeable, con algunas secreciones en el lumen de la tráquea. No se observa focos de condensación ni nódulos pulmonares mayores de 4 mm. La masa paratraqueal derecha ha disminuido de tamaño, actualmente tiene un diámetro menor de 16 mm en el plano axial. En examen previo medía 22 mm. No se observan nuevas lesiones mediastínicas ni supraclaviculares. Grandes vasos mediastínicos de trayecto y calibre normales Persiste elevación del hemidiafragma derecho, con desplazamiento del corazón hacia hemitórax izquierdo, determinando una atelectasia parcial de lóbulo medio y segmentos basales del lóbulo inferior ipsilateral No se observa derrame pleural ni pericárdico. Reservorio subcutáneo de la pared torácica con catéter con extremo distal en VD, sin cambios. Pequeña hernia hiatal por deslizamiento.

Impresión:
Disminución de tamaño de masa mediastínica. No hay aparición de lesiones nuevas. Resto del examen sin cambios.